Hallazgos:
Tráquea y bronquios principales permeables, de calibre conservado. No se observan focos de condensación. Nódulos de hasta 6 mm de diámetro algunos de los cuales corresponden a adenopatías intrapulmonares. Bandas atelectásicas en segmentos basales. Vasos mediastínicos de calibre conservado. La arteria pulmonar mide 25 mm., la aorta ascendente 25 mm y la aorta 20 mm. Linfonodos mediastínicos de número aumentado, con una adenopatía a nivel paratraqueal inferior derecha de 15 mm. de diámetro menor y 21 mm. de diámetro mayor. Adenopatías hiliares bilaterales. Adenopatías supraclaviculares y axilares bilaterales de hasta 12 mm. de diámetro menor. Corazón de tamaño normal. Pericardio y pleura sin alteraciones. Estructura ósea conservada.

Impresión:
Adenopatías mediastínicas, hiliares, supraclaviculares y axilares. Nódulos y adenopatías pulmonares. Sugerente de enfermedad linfoproliferativa.